Hallazgos: Vía aérea principal permeable. No se observan focos de condensación. Pequeños nódulos pulmonares de 4 mm en el lóbulo medio (imagen 155) y de 2 mm en segmento apical del lóbulo superior derecho (imagen 47). Bandas atelectásicas bibasales, de predominio en lóbulo inferior izquierdo. Derrame pleural laminar bilateral. Grandes vasos mediastínicos de calibre conservado. Mayor tamaño de las cámaras cardíacas derechas. No se observa linfonodos mediastínicos mayores de 10 mm. Aumento de tamaño difuso de la glándula tiroides con un nódulo hipodenso en el lóbulo derecho de 11 mm. Esqueleto torácico sin lesiones de aspecto agresivo. Cambios degenerativos en columna dorsal. Sonda enteral cursando por esófago, con extremo distal en tercio medio esofágico. Resto del examen sin cambios.
Impresión diagnóstica: Derrame pleural laminar bilateral. Cardiomegalia leve a expensas de cámaras derechas. Resto sin cambios significativos.